Informe de TC de tórax
Descripción de hallazgos: Tráquea y bronquios principales permeables. Grandes vasos mediastínicos de trayecto y calibre normales. No son visibles imágenes de condensación, ni nódulos pulmonares sospechosos. No se visualiza derrame pleural. No se observa linfonodos mediastínicos ni hiliares aumentados de tamaño. Corazón de tamaño normal, no se observa derrame pericárdico. Esqueleto torácico sin lesiones infiltrativas ni traumáticas. Cambios degenerativos de la columna dorsal.
Impresión: Examen sin evidencia de diseminación secundaria.